Tomografía computada de tórax

Descripción de hallazgos:
Tráquea y grandes bronquios permeables, de calibre normal. Pulmones de volumen y arquitectura conservados. En segmento apical posterior del lóbulo superior izquierdo hay un área mal delimitada de opacidad en vidrio esmerilado, nodular, de aproximadamente 8 mm (imagen 51). Nódulo alargado de 7 mm, parcialmente calcificado en lóbulo inferior izquierdo (imagen 227) . No observo área de condensación ni signos de enfermedad pulmonar intersticial. Corazón de tamaño normal, ateromatosis cálcica de aorta y arterias coronarias. No observo adenopatías hiliares ni mediastínicas. Aumento de tamaño de la glándula tiroides, de densidad heterogénea.

Impresión diagnóstica:
Opacidad nodular en vidrio esmerilado del lóbulo superior izquierdo, que se sugiere controlar. Nódulo parcialmente calcificado en lóbulo inferior izquierdo, de aspecto benigno. Ateromatosis aortocoronaria. Bocio.